TOMOGRAFÍA COMPUTADA DE TÓRAX

HALLAZGOS:
Vasos supraórticos de calibre habitual, con placas ateromatosas hipodensas en el origen de los vasos izquierdos, sin estenosis significativa. Aorta ascendente y arco aórtico de calibre normal, con placas ateromatosas parcialmente calcificadas, identificándose una saliente de perfil de morfología sacular en su aspecto inferior de 16 x 7 mm , sin hematoma intramural asociado. Aorta descendente con extensas placas ateromatosas hipodensas de aspecto irregular, identificándose dos salientes de perfil en su pared lateral izquierda en su segmento distal supradiafragmático que miden 12 x 9 mm y de 12 x 13, sin imágenes de hematoma intramural asociado. No se identifica flap de disección ni hematoma intramural en todo su trayecto. Se identifican múltiples arterias bronquiales dilatadas mediastínicas e hiliares bilaterales, de hasta 4 mm de diámetro. El tronco de la arteria pulmonar mide 26 mm. No se identifican defectos de llene en sus ramas principales. Corazón con crecimiento de la aurícula derecha. No se identifica derrame pericárdico. Escasas calcificaciones coronarias y del plano valvular aórtico. Tráquea y bronquios principales permeables. Múltiples diverticulos traqueales y de bronquios principales bilaterales de hasta 23 mm a derecha y 19 mm a izquierda. Bronquiectasias quisticas y varicosas bilaterales, con mayor compromiso de lobulo superior derecho y LII, con atelectasia parcial de dichos lóbulos. Impactaciones mucosas en la vía aérea distal en el lóbulo medio y ambos lóbulos inferiores. Enfisema pulmonar centrilobular avanzado destructivo, con mayor compromiso y distorsión de la arquitectura del lóbulo medio y lóbulo inferior derecho y enfisema paraseptal sustancial, con bulas enfisematosas en el lóbulo superior izquierdo. Tenues opacidades en vidrio esmerilado en el segmento anterior del lóbulo superior derecho y el lóbulo medio. Nódulo con calcificación periférica de 15 mm en el lóbulo superior izquierdo. Opacidad parenquimatosa que compromete el segmento posterior del lóbulo superior izquierdo y superior del lóbulo inferior izquierdo de 30 x 29 mm, de contornos irregulares, aspecto retráctil, que oblitera bronquios subsegmentarios y determina alteración de la arquitectura. Nódulo pulmonar sólido de 5 mm en segmento superior del lóbulo inferior derecho (imagen 145) y otro de 7 mm en del segmento basal medial del LID. Estructura ósea sin lesiones de aspecto agresivo.

IMPRESIÓN DIAGNÓSTICA:
Extensa enfermedad ateromatosa aórtica, con múltiples placas de aspecto irregular, sin evidencia de disección o hematoma intramural. Aneurismas saculares del arco aórtico(1) y aorta descendente distal (2). Dilatación de arterias bronquiales. Aurícula derecha aumentada de tamaño. Atelectasia parcial del lóbulo superior derecho y lóbulo inferior izquierdo con múltiples bronquiectasias varicosas. Enfisema pulmonar bilateral con bulas enfisematosas. Opacidad pulmonar del lóbulo superior izquierdo, de naturaleza indeterminada. Opacidades en vidrio esmerilado del lóbulo superior derecho y medio, que puede tener un origen inflamatorio. Nódulos pulmonares derechos, indeterminados.